TC de tórax
Hallazgos: Se han resuelto la mayor parte de las opacidades en vidrio esmerilado que eran visibles en estudio previo. Nódulo en vidrio esmerilado de 6 mm en lóbulo superior derecho (imagen 53) que puede corresponder a una opacidad residual. Árbol traqueo-bronquial principal permeable. Signos de resección del lóbulo inferior izquierdo. No se observan imágenes de condensación. No han aparecido nódulo pulmonares mayores a 4 mm. Superficies pleurales y pericardio sin alteraciones. No se observa derrame pericardico. Grandes vasos mediastínicos de trayecto y calibre conservados. No se observan linfonodos mediastínicos aumentados de tamaño. Esqueleto torácico sin lesiones traumáticas ni infiltrativas evidentes. Espondilosis dorsal multisegmentaria. HALLAZGOS: Resolución de gran parte de la opacidades pulmonares que eran visibles en estudio previo. Nódulo sub sólido del lóbulo superior derecho, indeterminado.